TC de tórax
Antecedentes: Disfunción del injerto hepático. HD por varices post-ligadura. Shock séptico.
Hallazgos: Tubo traqueal bien situado. Secreciones traqueobronquiales. Derrame pleural derecho moderado y atelectasia pulmonar adyacente. Banda atelectásicas basales izquierdas. Vía venosa en vena cava superior. Aorta y arteria pulmonar de calibre normales. Corazón normal. Leve derrame pericárdico. Endoprótesis esofágica desde la altura de la carina hasta la unión esofagogástrica con menor calibre en el tercio medio. Sonda enteral avanzada al fondo gástrico. Adyacente a la pared del esófago se observa una colección alargada, de 8 cm de longitud con densidad en rango hemático (69 UH) con material denso heterogéneo en la periferia y en la región central inferior. No se observan signos de sangramiento activo. Aumento de densidad tejido adiposo periesofágico. Linfonodos hiliares y mediastínicos de tamaño normal. Estructura ósea sin lesiones destructivas o infiltrativas.
Impresión: Hematoma de la pared del esófago. Endoprótesis esofágica permeable. Moderado derrame pleural derecho y atelectasia pasiva. Bandas atelectásicas basales izquierdas.